TC de tórax
Descripción de hallazgos: Examen limitado técnicamente por artefacto de movimiento. Árbol tráqueo-bronquial principal permeable. No se observan nódulos mayores de 4 mm. Opacidades reticulares y líneas irregulares bilaterales, con bronquiectasias y bronquiolectasias por tracción, de predominio basal, asociado a áreas de atenuación en vidrio esmerilado mayores a derecha y condensación principalmente en los segmentos basales del LID. Al comparar con previos ha aumentado significativamente el compromiso fibroso y se han agregado las opacidades de relleno alveolar descritas. No se observan áreas de panalización. No se observa derrame pleural. Linfonodos mediastínicos levemente aumentados de tamaño. Grandes vasos mediastínicos de trayecto y calibre normal. Aterosclerosis aórtica y coronaria. Corazón de tamaño normal.
Impresión: Signos de enfermedad intersticial con elementos de fibrosis, no UIP que ha progresado al comparar con estudios previos. Focos de condensación bilateral mayor a derecha que pueden corresponder a neumonia, focos de neumonia organizada y/exacerbación de su enfermedad intersticial.